HALLAZGOS:
Se obtiene contraste adecuado de la arteria pulmonar y sus ramas. No se identifica defecto de llene sugerentes de trombo. Tronco de la arteria pulmonar de calibre normal. Cámaras cardíacas de tamaño normal. Derrame pericárdico de moderada cuantía, con discreto realce y aumento grosor del pericardio. Extenso derrame pleural derecho encapsulado de predominio basal y posterior, con burbujas de gas en su espesor. Condensación y disminución de volumen del lóbulo inferior derecho y lóbulo medio. Imagen redondeada hipodensa con nivel liquido, en segmentos basales del LID de 6 cm de diámetro. Bandas atelectásicas en língula y lóbulo inferior izquierdo. Derrame pleural laminar izquierda. Linfonodos mediastínicos discretamente aumentada tamaño, posiblemente reactivos. Aorta de trayecto y calibre normales. Escasas placas calcificadas en las paredes aórticas.

IMPRESIÓN:
Sin evidencia de tromboembolismo pulmonar. Derrame pleural encapsulado derecha. Condensación del LM y LID con imagen sugerente de absceso en el LID. Pericarditis.